TC DE TÓRAX

DESCRIPCIÓN DE HALLAZGOS:
Cerclaje de alambre esternal. El plano adiposo retro-esternal se ve conservado, hay un engrosamiento focalizado del plano pericárdico a nivel retro-esternal, donde alcanza un espesor de hasta 8 mm, no calcificado a nivel del tracto de salida del ventrículo derecho y tronco de la arteria pulmonar, se observa ausencia de plano de clivaje entre el pericardio y estas estructuras, lo que sugiere una adherencia a este nivel. La aorta torácica es de calibre normal, hay calcificaciones finas en la raíz aórtica, no se observa calcificación de la aorta descendente, hay moderadas calcificaciones lineales en el arco aórtico. Arteria pulmonar de calibre normal. Corazón de tamaño global conservado. No hay calcificaciones en el pericardio. Árbol traqueo bronquial principal permeable. En el parénquima pulmonar se ve opacidades nodulares cuyo diámetro no supera los 2 mm en segmento basal, en la periferia del lóbulo superior derecho e en el limite entre segmento anterior y posterior, otra de similares características adosada a la pleura en el segmento anterior del lóbulo superior derecho hay una tercera de similares características en el plano cisural a izquierda. No hay signos de enfermedad pulmonar intersticial. No hay derrame pleural. No se observa adenopatías mediastínicas.

IMPRESIÓN:
Engrosamiento focalizado del pericardio retro-esternal, adherencia del tracto de salida del ventrículo derecho a pericardio engrosado. Ateromatosis calcificada aórtica de carácter leve. Pequeños nódulos pulmonares de aspecto benigno.